Informe de TC de tórax

Hallazgos:
Vía aérea principal permeable. No se observa focos de condensación ni derrame pleural. Pequeños nódulos pulmonares en el lóbulo superior derecho, de hasta 4 mm. Grandes vasos mediastínicos de trayecto y calibre conservados. Corazón de tamaño normal. Extensas calcificaciones en arterias coronarias. Linfonodos mediastínicos de tamaño normal. Esqueleto torácico sin lesiones destructivas.

Impresión diagnóstica:
Pequeños nódulos pulmonares derechos de naturaleza indeterminada. Ateromatosis coronaria.